Tomografía computada de tórax

Descripción de hallazgos:
Se logra adecuada opacificación de la arteria pulmonar principal, la cual se observa aumentada de calibre a nivel de su tronco principal llegando a medir aproximadamente 4,7cm. En forma bilateral se observan defectos de llene endoluminales periféricos en las arteria pulmonares, compatibles con trombos, que parten en la rama principal izquierda y se extienden hasta la rama lobar superior, de la língula y en ambas ramas interlobares. Trombo a nivel de la bifurcación de la rama principal derecha, que se extiende hacia la rama interlobar y lobar del lóbulo superior. En la aorta, inmediatamente distal a la emergencia de la arteria subclavia izquierda se observa defecto de llene que ocupa aproximadamente el 50% del lumen de superficie irregular y que se extiende hasta aproximadamente la emergencia del tronco celiaco, se asocia a dilatación del tercio medio de la aorta descendente hasta 4cm y alcanza un diámetro máximo de aproximadamente 7,6cm, con sus paredes parcialmente calcificadas por fuera del trombo descrito. Adecuada emergencia de las ramas principales de la aorta abdominal. Arterias iliacas de calibre normal. Pulmones hipoinsuflados con algunas opacidades parenquimatosas marginales, que en el contexto de TEP pueden corresponder a áreas de infarto hemorrágico. Condensaciones bibasales probablemente atelectásicas. Derrame pleural bilateral, mayor a derecha donde es de moderada a severa cuantía. Corazón aumentado de tamaño, a expensas de mayor tamaño de la aurícula y ventrículo derechos. Hígado de forma y tamaño normales, sin lesiones focales evidentes. Vía biliar de calibre normal. Vesícula biliar distendida de pared delgada. Páncreas pequeño. Glándulas suprarrenales y bazo de forma y tamaño normal. Riñón izquierdo de forma, tamaño y grosor parenquimatoso normales. Sin nefrolitiasis, hidroureteronefrosis ni colecciones perirrenales. No se visualiza riñón derecho. Vejiga parcialmente visualizada, no evaluable. Estómago poco distendido. Intestino delgado y colon de calibre normal. Formaciones sólido-quísticas anexiales derechas, y distensión de la cavidad uterina con contenido líquido. No se observa líquido libre en hemiabdomen superior. Acuñamiento anterior del cuerpo vertebral L1.

Impresión diagnóstica:
Aneurisma de la aorta tóraco abdominal con extenso trombo mural. Tromboembolismo pulmonar de amabas ramas principales, con signos de hipertensión pulmonar y disfunción ventricular derecha. Opacidades parenquimatosas sugerentes de áreas de infarto hemorrágico en el contexto de TEP. Condensación parenquimatosa pulmonar bibasal, probablemente atelectásica y derrame pleural bilateral. Formaciones sólido-quísticas anexiales derechas, que se sugiere estudiar dirigidamente Monorreno izquierdo. Acuñamiento anterior del cuerpo vertebral L1.